Tomografía computada de tórax

Hallazgos:
Se obtiene una adecuada opacificación de la arteria pulmonar y sus ramas, no observándose imágenes endoluminales sugerentes de trombos. Tronco de arteria pulmonar de calibre normal Aorta permeable, de calibre normal. Corazón de tamaño normal, con relación VD/VI menor a 1. No se observa linfonodos mediastínicos aumentados de tamaño. Árbol tráqueo-bronquial principal permeable. Pulmones bien insuflados, sin imágenes de condensación. Moderado enfisema centolobulillar y paraseptal de predominio en ambos ápices pulmonares. Leve derrame pleural derecho y laminar a izquierda..

Impresión diagnóstica:
Examen negativo para TEP. Leve derrame pleural laminar bilateral. Enfisema pulmonar bilateral.